Descripción de hallazgos: Traquea y vía aérea central permeable. Compromiso pulmonar difuso caracterizado por aumento de la densidad en vidrio esmerilado multifocal, asociado a áreas de consolidación, distribuidas en ambos campos, con predominio en el lóbulo superior e inferior a derecha. No observo lesiones pulmonares cavitadas ni quistes pulmonares. No observo derrame pleural ni derrame pericárdico. Corazón de tamaño normal. Aorta y arteria pulmonar de tamaño normales. Adenopatías mediastínicas paratraqueales superiores, subcarinales y en el hilio pulmonar derecho.
Impresión diagnóstica: Compatible con extensa neumonia multifocal, el componente predominante en vidrio esmerilado, plantea como primera posibilidad una neumonia por germen oportunista.